Tomografía computada de tórax
Hallazgos: Árbol traqueo-bronquial principal permeable. Pulmones adecuadamente insuflados Pequeños nódulos sólidos en los lóbulos superior derecho, medio e inferiores bilaterales, la mayoría de ubicación subpleural, de entre 2 y 5 mm. Dos opacidades lineales con contorno nodular en el ápice pulmonar derecho, de 6 mm. No se observan linfonodos mediastínicos aumentados de tamaño. Corazón de tamaño normal. Grandes vasos mediastínicos de trayecto y calibre normales, permeables. Mínima ateromatosis aortica. Superficies pleural y pericárdica sin alteraciones. Mínimos cambios degenerativos de columna dorsal.
Impresión: Pequeños nódulos pulmonares de aspecto indeterminado. Mínima ateromatosis aortica.